Hallazgos: Árbol traqueo bronquial principal permeable. No se observan imágenes de condensación ni nódulos sospechosos. Granuloma calcificado basal derecho, sin cambios. Atelectasias subsegmentarias basal derecha y lingular. Quiste enfisematoso basal izquierdo, aislado. No se observa derrame pleural ni pericárdico. Corazón y grandes vasos sin variaciones, respecto a examen previo. Ateromatosis aorto-coronaria. Resto sin variaciones.
Impresión: Examen sin evidencias de diseminación de patología de base.